Hallazgos:
Árbol traqueo-bronquial principal permeable. Disminución de tamaño y la vascularizacion del nódulo central del lóbulo inferior izquierdo, mide 16 mm ( img 95, antes medía 20 mm), presenta ocupación del bronquio para segmentos basales y vidrio esmerilado en parenquima del LII adyacente, lo que podría estar en relación a hemorragia. Los nódulos periféricos del LII han disminuido de tamaño, el mayor de ellos mide 5 mm ( img 116 , antes medía 8 mm). No han aparecido nuevos nódulos. Superficies pleurales y pericardio sin alteraciones. Vasos mediastínico de calibre normal. El tronco de la arteria pulmonar mide 27 mm . Arteria subclavia derecha aberrante. Persiste masa de adenopatías hiliares izquierdas, sin cambios de tamaño pero con menor vascularizacion. No se observan linfonodos mediastínicos aumentados de tamaño. No se identifica la lesión descrita en la pared torácica. Esqueleto toracico sin lesiones traumáticas ni destructivas. Ya no es visible el nódulo intercostal de la pared torácica.

Impresión:
Nódulos pulmonares de menor tamaño respecto a estudio previo. Ocupación bronquial y foco de vidrio esmerilado del LII sugerente de hemorragia en relación a nódulo peribronquial. Adenopatías hiliares izquierdas estables en tamaño.